Descripción de hallazgos: Tráquea y bronquios principales permeables. Campos pulmonares adecuadamente insuflados, sin imágenes de condensación. No se observa derrame pleural ni neumotórax. Grandes vasos mediastínicos de calibre y trayecto conservado. No se identifican linfonodos mediastínicos ni hiliares aumentados de tamaño. Corazón de tamaño normal. Pericardio impresiona sin alteraciones. Esqueleto óseo torácico sin lesiones óseas traumáticas ni destructivas evidentes. Pequeñas imágenes hipodensas hepáticas, posiblemente quistes, la mayor de 7 mm.
Impresión diagnóstica: Examen sin hallazgos patológicos.